Informe de TC de tórax

Hallazgos:
Se obtiene contraste adecuado de la arteria pulmonar y sus ramas. El tronco de la arteria pulmonar se observa de calibre normal. No se observa defectos de llene sugerentes de trombos. Cámaras cardíacas de tamaño normal. Relación ventrículo derecho - ventrículo izquierdo menor a 1. El árbol bronquial se observa permeable. No se observa focos de condensación pulmonar. Ascenso de la cúpula frénica derecha y finas bandas atelectásicas en la base de este pulmón. Pequeña hernia hiatal.

Impresión diagnóstica:
Examen negativo para tromboembolismo pulmonar.